Descripción de hallazgos: Ha disminuido levemente la masa del lóbulo superior derecho en la región que contacta con el mediastino. A este nivel tenía un grosor máximo de 15 mm y actualmente un grosor de 13 mm. Las dimensiones céfalo-caudal no presentan variación. El nódulo adyacente de 15 mm no presenta cambios. Nódulo parcialmente calcificado también sin variaciones. Nódulos calcificados bilaterales. Moderado engrosamiento pleural derecho. No se observan signos de invasión de la pared torácica. Enfisema pulmonar centrolobulillar y paraseptal con bulas apicales. Grandes vasos de calibre y configuración normal. Ateromatosis aórtica y de arterias coronarias. Linfonodos mediastínicos de tamaño normal. Engrosamiento concéntrico y difuso de la pared del esófago en el tercio superior.
Impresión diagnóstica: Leve disminución de volumen de la masa del lóbulo superior derecho. Enfisema pulmonar. Engrosamiento concéntrico de la pared del esófago del tercio superior.